TC de tórax

Descripción de hallazgos:
Persiste el defecto de llene en rama segmentaria basal ántero-medial izquierda de la arteria pulmonar, compatible con trombo. Ya no se observa el área de menor captación del contraste en pulmón atelectásico de la base derecha. Condensación y atelectasia de segmentos basales de ambos lóbulos inferiores, mayor que en examen previo. Ha aumentado el derrame pleural bilateral, actualmente es de moderada cuantía. Opacidades en vidrio esmerilado en el lóbulo superior derecho. No se observan nódulos mayores a 4mm. Árbol tráqueo-bronquial principal permeable, tubo traqueal bien posicionado. No se observa derrame pericárdico. Corazón de tamaño normal, con relación VD/VI menor a uno. Grandes vasos mediastínicos de trayecto y calibre normales. Catéter subclavio derecho con su extremo en la aurícula derecha. Esófago torácico moderadamente distendido con contenido líquido, y con aparente engrosamiento difuso de su pared. Sonda enteral con extremo distal dirigido hacia abdomen. Hernia hiatal. No se observan linfonodos mediastínicos aumentados de tamaño.

Impresión:
Hallazgos compatibles con tromboembolismo pulmonar de aspecto agudo a nivel segmentario, sin evidencia de sobrecarga del VD. Condensación y atelectasia de segmentos basales de ambos lóbulos inferiores, de posible origen inflamatorio-infeccioso. Moderado derrame pleural bilateral, mayor que en examen previo.